TC de tórax
Antecedentes clínicos: CA de recto. Control.
Descripción de hallazgos: Tráquea y bronquios permeables, de calibre conservado. Parénquima pulmonar sin focos de condensación ni nódulos sospechosos. Superficies pleurales normales, sin derrame. Corazón y grandes vasos sin cambios. No se observan linfonodos hiliares o mediastínicos aumentados de tamaño. No se observan lesiones óseas.
Impresión diagnóstica: Examen sin hallazgos sugerentes diseminación secundaria en el tórax y sin cambios al comparar con estudio anterior.